TC de tórax

Hallazgos:
Tráquea y bronquios principales permeables. Derrame pleural izquierdo, de moderada cuantía, con signos de loculación y engrosamiento pleural algo irregular de hasta 6 mm. Derrame pleural derecho marginal. Atelectasia pasiva en el LII y gruesa banda atelectásica en la língula. Corazón de tamaño normal. Leve derrame pericárdico. Grandes vasos mediastínicos de calibre y trayecto conservado. Linfonodo en grasa epipericárdica que mide 9 mm en su eje menor. Persisten linfonodos paracardiacos aumentados de tamaño. Resto de linfonodos mediastínicos e hiliares de tamaño normal. Adenopatías parietales izquierdas. Esqueleto torácico sin lesiones infiltrativas ni traumáticas evidentes.

Impresión diagnóstica:
Derrame pleural izquierdo de moderada cuantía, loculado, con engrosamiento pleural, sospechoso de compromiso neoplásico secundario. Adenopatías descritas previamente sin cambios. Derrame pleural marginal derecho.